Descripción de hallazgos:
Tráquea y bronquios centrales permeables. Numerosos nódulos pulmonares bilaterales de distintos tamaños, más abundantes en las bases, los de mayor tamaño corresponden a un nódulo en contacto con la cisura mayor derecha en el segmento anterior del lóbulo inferior derecho, de 10 mm, triangular, un nódulo subpleural basal posterior del lóbulo inferior derecho de 7 mm, y un nódulo paracisural a izquierda de 7 mm. Tenue opacidad reticular fina periférica en algunas áreas de los lóbulos inferiores, sin conformar un patrón difuso, tampoco asociado a panalización. En mediastino no se observan adenopatías. La aorta torácica muestra finas calcificaciones parietales. Corazón es de tamaño normal. No hay derrame pleural ni pericárdico. Los cortes del abdomen superior muestran una imagen sugerente de un divertículo en fondo gástrico.

Impresión:
Numerosos nódulos pulmonares bilaterales, como principales diagnósticos diferenciales plantean granulomas versus implantes secundarios. Se sugiere comparar con estudios previos. Divertículo gástrico. Tenue alteración intersticial inespecífica bibasal.